Tomografía computada de tórax
Descripción de hallazgos: Tráquea y bronquios principales permeables. Pulmones adecuadamente insuflados, sin imágenes de condensación ni nódulos sospechosos. Pequeño nódulo en vidrio esmerilado de 4 mm (imagen 127) en segmento apical del lóbulo superior derecho. Pequeños nódulos sólidos en el segmento medial del lóbulo medio de 3 mm (imagen 207), en el segmento basal lateral del LID (im 255) y en el segmento basal lateral del lóbulo inferior izquierdo (imagen 312). Superficie pleural y pericardio sin alteraciones. Corazón de tamaño normal. Grandes vasos mediastínicos de trayecto y calibre conservado. No se aprecian linfonodos mediastínicos aumentado de tamaño. Linfonodos calcificados hiliares derechos y paraesofágico. Esqueleto torácico sin lesiones traumáticas ni de aspecto agresivo. No se identifica alteración de las partes blandas preesternales ni adenopatías a la porción visible del cuello.
Impresión: Examen sin hallazgos de significado patológico.